TOMOGRAFÍA COMPUTADA DE TÓRAX
HALLAZGOS: Árbol tráqueo bronquial principal permeable. Regresión prácticamente completa de los focos neumónicos visibles en el estudio previo, persistiendo tenues opacidades en vidrio esmerilado parcheadas, que otorgan un aspecto de mosaico. Retículo subpleural asociado a bronquielectasias por tracción en segmento medial del LM, sin cambios. Gruesas bandas parenquimatosas retráctiles asociadas a bronquiectasias, disminución de volumen y distorsión de la arquitectura pulmonar, parcialmente calcificadas, en segmento apical del LSD y superior del LID, y en menor medida apicoposterior del LSI, sin cambios. Leve enfisema centroacinar. Superficies pleurales y pericardio sin alteraciones. Cardiomegalia global. Calcificaciones coronarias. Grandes vasos mediastínicos de calibre normales. Origen común de ACC izquierda y tronco braquiocefálico derecho como variante. Placas de ateroma mixtas en pared aórtica y de troncos supraaórticos. Destaca una predominantemente blanda y de bordes irregulares en el arco. No se observan linfonodos mediastínicos aumentados de tamaño. Dilatación de la vía biliar extrahepática, mide 11 mm en colédoco, sin cambios. No se observa lesiones óseas de aspecto agresivo. Cambios degenerativos multisegmentarios de la columna dorsal. Secuela de fractura costocondral en cuarto arco costal derecho.
IMPRESIÓN: Regresión prácticamente completa de los focos neumónicos, con persistencia de tenue vidrio esmerilado parcheado de aspecto residual. Cambios fibrocicatriciales bilaterales sin cambios. Leve enfisema pulmonar. Cardiomegalia global. Ateromatosis aortocoronaria y de troncos supraaórticos, con placa de aspecto vulnerable en el arco. Dilatación de la vía biliar extrahepática, sin cambios. Resto sin cambios significativos que consignar.